Informe de TC de tórax
Hallazgos: Árbol raqueo-bronquial principal permeable. No se observan imágenes de condensación ni nódulos sospechosos. Superficies pleurales y pericardio sin alteraciones. Corazón de tamaño normal. Calcificación en el plano valvular aórtico. Grandes vasos mediastínicos de trayecto y calibre normales, permeables. Ateromatosis calcificada aórtica y de vasos supraórticos. No se observan linfonodos mediastínicos aumentados de tamaño. Esqueleto torácico sin lesiones destructivas evidentes. Aumento de tamaño de la glándula tiroides.
Impresión: Examen sin evidencia de diseminación torácica. Ateromatosis cálcica aórtica y de vasos supra aórticos. Bocio leve.